TOMOGRAFÍA COMPUTADA DE TÓRAX

ANTECEDENTES:
Leiomiosarcoma retroperitoneal.

HALLAZGOS:
Tráquea y bronquios principales permeables. No han aparecido nódulos pulmonares sospechosos. No se observa linfonodos mediastínicos aumentados de tamaño. Corazón de tamaño normal. Pericardio fino. Superficie pleural lisa. Discreto aumento de tamaño de glándula tiroidea, sin cambios.

IMPRESIÓN:
Sin hallazgos sugerentes de diseminación intratorácica de su enfermedad de base.